Descripción de hallazgos:
Examen técnicamente adecuado, con buena opacificación de la arteria pulmonar y sus ramas. Trombos de aspecto agudo en arterias segmentarias lingular inferior, medial y lateral del lóbulo medio y en arterias subsegmentarias anterior del lóbulo superior derecho y bibasales. Tronco de la arteria pulmonar de 21 mm de diámetro. Cámaras cardiacas con relación VD/VI menor a 1. Restantes vasos mediastínicos sin alteraciones. Linfonodo subaórtico de 13 mm. Laminar derrame pleural izquierdo. Superficie pericárdica sin alteraciones. Árbol traqueo-bronquial principal permeable. Foco de condensación periférico de base pleural en segmento basal anteromedial del lóbulo inferior izquierdo, de densidad heterogénea, con componente en vidrio esmerilado. No se observa nódulos pulmonares mayores de 5 mm. Atelectasias subsegmentarias bibasales. Escoliosis de columna vertebral en S itálica que se acompaña de espondilosis dorsal la que, asociada a secuelas de fracturas costales a izquierda determina deformidad de la caja torácica.

Impresión:
Tromboembolismo pulmonar bilateral segmentario y subsegmentario de aspecto agudo, sin signos de sobrecarga del ventrículo derecho. Foco de condensación basal izquierdo sugerente de infarto - hemorragia pulmonar. Mínimo derrame pleural izquierdo. Adenopatía mediastínica, inespecífica.